TC de tórax
Hallazgos: Árbol tráqueo-bronquial principal permeable. Leve dilatación cilíndrica de bronquios segmentarios en el LM. Grandes vasos mediastínicos de trayecto y calibre normal. Pulmones bien insuflados. Se observa bandas atelectásicas en lóbulos inferiores y lóbulo medio derecho. No hay evidencia de nódulos. No se observa derrame pleural. No se demuestra adenopatias mediastínicas. Corazón de tamaño normal. Morfología esternal compatible con pectus excavatum, con índice de Haller de 2, y significativa inclinación del esternón con el lado derecho mas alto, en aproximadamente 17 grados. En cortes abdominales se ve disminución de la atenuación hepática compatible con esteatosis.
Impresión diagnóstica: Bandas atelectásicas bilaterales, leve bronquiectasia. Pectum excavatum leve y tilt esternal moderado.